TOMOGRAFÍA COMPUTADA DE TÓRAX

HALLAZGOS:
Vía aérea principal permeable. No se observa focos de condensación. Persiste nódulo sólido redondo de 4 mm en el segmento apicoposterior de lóbulo superior izquierdo, sin cambios. No han aparecido otros nódulos. No se observa derrame pleural. Grandes vasos mediastínicos permeables y de calibre conservado. Reservorio en región pectoral derecha, con extremo de catéter en vena cava superior. Corazón de tamaño normal. No se observa derrame pericárdico. Tampoco adenopatías ni lesiones óseas de carácter agresivo.

IMPRESIÓN:
Nódulo pulmonar del lóbulo superior izquierdo, sin cambios.